HALLAZGOS:
Tubo de drenaje pleural izquierdo en la cisura mayor. Ha disminuido significativamente el derrame pleural, que actualmente es de escasa cuantía ubicado en la región posteromedial basal asociado a mínimo neumotórax. Tráquea y bronquios principales permeables y de calibre normal. Parénquima pulmonar de estructura normal, con pequeño foco atelectásico en segmento basal posterior de lóbulo inferior izquierdo. No se observan nódulos. Grandes vasos de calibre trayecto normales, Aorta ascendendente mide 28 mm., el tronco de la arteria pulmonar mide 26 mm. y la aorta descendente mide 21 mm. de diámetro mayor. Corazón de tamaño normal. Pericardio sin alteraciones. No se observa linfonodos mediastínicos aumentados de tamaño. Leve enfisema subcutáneo izquierdo.

IMPRESIÓN:
Hemoneumotórax de menor cuantía comparado con estudio previo.